ANTECEDENTES CLÍNICOS: Compromiso de conciencia en estudio progresivo, daño hepático crónico, colección muscular en línea media infraumbilical, influenza A positivo.
DESCRIPCIÓN DE HALLAZGOS: Vía aérea principal permeable. Tubo traqueal a 26 mm de la carina. Atelectasia parcial de los lóbulos inferiores. Focos de condensación y vidrio esmerilado parcheados periféricos y peribroncovasculares en los lóbulos superiores. No se observa derrame pleural. Catéter central izquierdo con extremo distal insinuado vena cava inferior. Sonda enteral avanzada a abdomen. Grandes vasos mediastínicos de tamaño no valorable por artefacto de movimiento cardíaco. Corazón de tamaño normal, no se observa derrame pericárdico. No se identifica adenopatías. Signos de edema del tejido adiposo subcutáneo de la pared toracoabdominal posterior. No se observa lesiones óseas infiltrativas.
IMPRESIÓN: Focos de condensación y vidrio esmerilado bilaterales, posiblemente en contexto inflamatorio - infeccioso (neumonía viral).